HALLAZGOS:
Árbol traqueo bronquial principal permeable. No se evidencian focos de condensación pulmonar. No hay signos de derrame pleural ni neumotórax. Grandes vasos mediastínicos de calibre y trayecto conservado. No se observan linfonodos aumentados de tamaño a nivel mediastino ni hiliar. Corazón de tamaño conservado.

IMPRESIÓN:
Examen sin hallazgos de significado patológico.